Hallazgos: Examen con artefacto de movimiento respiratorio, lo que limita su evaluación. En estas lesiones se observa: Árbol traqueo-bronquial principal permeable. Tubo endotraqueal con extremo distal a 41 mm de la carina. Se han resuelto las opacidades en vidrio esmerilado bilaterales. Persiste el engrosamiento septal, de similar extensión y densidad. El foco de condensación del lóbulo medio persiste de similar tamaño y morfología que en estudio previo. Atelectasia pasiva casi completa del lóbulo inferior derecho y bandas atelectásicas en el lóbulo inferior izquierdo y en ambos lóbulos superiores. Derrame pleural derecho moderado, sin signos de loculación y derrame laminar a izquierda sin cambios. Corazón aumentado de tamaño. No se observa derrame pericárdico. Ateromatosis coronaria. Grandes vasos mediastínicos de calibre normal. Leve ateromatosis aórtica y de vasos supraaórticos. Catéter de hemodiálisis yugular derecho con extremo distal en aurícula derecha. Adenopatía paratraqueal superior derecha y paraaórticas de hasta 12 mm, sin cambios.
Impresión: Derrame pleural moderado derecho y laminar izquierdo, sin cambios. Signos de congestión pulmonar y cardiomegalia.